TC de tórax
Descripción de hallazgos: Vía aérea principal permeable. No se observa focos de condensación. Tenue retículo subpleural en el aspecto posterior de lóbulos inferiores, de aspecto hipoventilatorio. Quiste aéreo de 15 mm de pared fina en segmento basal lateral derecho, sin cambios. No han aparecido nódulos pulmonares. Superficies pleurales y pericardio sin alteraciones. Corazón de tamaño normal. Grandes vasos mediastínicos de trayecto y calibre conservado. No se observa adenopatías mediastínicas. Tiroides de tamaño normal con pequeños nódulos hipodensos estables. Esqueleto torácico sin lesiones de aspecto agresivo.
Impresión diagnóstica: Sin evidencia de diseminación torácica del primario conocido. Resto sin cambios.